Tomografía computada de tórax

Descripción de hallazgos:
Examen técnicamente adecuado, con buena opacificación de la arteria pulmonar y sus ramas. No se observan defectos de llene en el árbol arterial pulmonar compatibles con trombos. Tronco de la arteria pulmonar de 31 mm de diámetro. Resto de los grandes vasos mediastínicos de calibre normal con extensa ateromatosis parcialmente calcificada aórtica, de vasos supraaórticos de arterias coronarias. Severa dilatación de la aurícula derecha, del anillo valvular tricuspídeo y en menor medida del ventriculo derecho, con signos de sobrecarga de cavidades derechas, con relación VD/VI > 1. Sin derrame pericárdico significativo. Adenopatías paratraqueales inferiores bilaterales de hasta 12 mm. Vía aérea central permeable con engrosamiento bronquial difuso. Del parénquima pulmonar se identifican múltiples nódulos centrolobulillares con morfología en árbol en todo los lóbulos pulmonares brote de predominio lóbulos inferiores, se asocia a focos de condensación - atelectasia extensos en ambos lóbulos inferiores y en menor medida del segmentos anterior del lóbulo superior derecho y lóbulo medio. Derrame pleural bilateral de leve-moderada cuantía a derecha y escasa cuantía a izquierda. No se identifica neumotórax. Hígado de contornos algo irregulares, aumentada de tamaño con signos de congestión. Extensa ateromatosis cálcica de la arteria esplénica. Diminución de tamaño de ambos riñones el derecho presenta imagen redondeada hipodensa de 24 mm de aspecto quístico. Extenso edema difuso de partes blandas. Esqueleto torácico sin lesiones óseas de aspecto agresivo. Imagen lítica de bordes escleróticos geográficos de aspecto no agresivo con algunas trabéculas verticales, solo visible reconstrucción coronal, podría corresponder a hemangioma. Múltiples fracturas costales de aspecto no reciente. A derecha del segundo al cuarto arcos costales anteriores, la última de menor temporalidad y del cuarto al séptimo arcos costales posteriores, esta última con signos de no unión. A izquierda del segundo y quinto arcos costales anteriores y del sexto al octavo arcos costales posteriores. La del sexto arco con signos de no unión.

Impresión diagnóstica:
Examen sin evidencias de tromboembolismo pulmonar. Neumonía multifocal de predominio lóbulos inferiores y bronquiolitis respiratoria de todos los lóbulos pulmonares, considerar en el diagnóstico diferencial tuberculosis con diseminación endobronquial. Severa dilatación de las cámaras cardíacas derechas en especial de la aurícula. Dilatación del tronco de la arteria pulmonar que podría estar en contexto de hipertensión pulmonar. Derrame pleural bilateral de leve-moderada cuantía a derecha y mínima cuantía a izquierda. Adenopatías mediastínicas. Ateromatosis aórtica, de vasos supraaórticos y arteria coronaria. Signos de daño hepático crónico y congestión hepática. Signos de nefropatía crónica bilateral. Múltiples fracturas costales de aspecto no reciente algunas con signos de la unión.